Hallazgos:
Vía aérea principal permeable. Pequeñas bandas atelectasicas bibasales. No se observa condensación, nódulos de más de 4 mm ni derrame pleural. Superficies pleurales y pericárdicas sin alteraciones. Corazón de tamaño normal. Grandes vasos mediastínicos de trayecto y calibres normales. El tronco de la arteria pulmonar mide 23 mm. y la aorta ascendente mide 27 mm. No se observan linfonodos mediastínicos de más de 10 mm. de diámetro. No se observan lesiones destructivas en esqueleto torácico.

Impresión:
Pequeñas bandas atelectasicas bibasales.